Hallazgos:
Árbol traqueo-bronquial principal permeable, con leve engrosamiento de las paredes bronquiales. Pulmonares sin imágenes de condensación. Persisten las opacidades en vidrio esmerilado en los lóbulos superiores compatibles con cambios post actínicos, así como las opacidades en vidrio esmerilado perihiliares y las bronquiolectasias aisladas de los lóbulos superiores. Se ha resuelto un foco de vidrio esmerilado peribroncovascular del segmento superior del lóbulo inferior izquierdo. Leve disminución de tamaño de algunos de los nódulos pulmonares bilaterales, a modo ejemplo, los nódulos de mayor tamaño ubicado en los segmentos anterior del LSD y lingular miden actualmente 5 mm (previamente 7 mm, imágenes 123 y 140). No han aparecido otros nódulos. No se observa derrame pleural ni pericárdico. Corazón de tamaño normal. Grandes vasos mediastínicos de trayecto y calibre normales. No han aparecido linfonodos mediastínicos ni hiliares aumentados de tamaño. No hay variaciones significativas en el tamaño del tejido de partes blandas del mediastino anterior, mide aproximadamente 51 x 11 x 37 mm, de similares características y sin efecto de masa. Esqueleto torácico sin lesiones infiltrativas evidentes. Reservorio de quimioterapia pectoral derecho con catéter con extremo distal en vena cava superior, sin cambios de posición.

Impresión:
Tejido de partes blandas mediastínico anterior, sin variaciones significativas. Nódulos pulmonares bilaterales indeterminados, algunos de leve mayor tamaño. Cambios post actínicos pulmonares bilaterales. Resto del examen sin cambios significativos.